Descripción de hallazgos:
Aorta torácica permeable y de calibre conservado, sin imágenes parietales espontáneamente hiperdensas en el flap de disección. Origen de los troncos supraaórticos permeables, de calibre conservado. Placas de ateroma mixtas en aorta descendente, de superficie irregular. Tronco de la arteria pulmonar de calibre conservado. No se observa imágenes sugerentes de trombos. Corazón de tamaño conservado. Calcificaciones en las arterias coronarias. Linfonodos mediastínicos de tamaño conservado. Tráquea permeable con tubo endoluminal aproximadamente 40 mm de la carina. Ocupación por contenido hipodenso del bronquio lobar inferior derecho. Condensación y atelectasia de los lóbulos inferiores y de partes de las regiones posteriores de los lóbulos superiores. Opacidades de relleno alveolar nodulares y en vidrio esmerilado en los lóbulos superiores, de distribución peribroncovascular. Derrame pleural bilateral, moderado a derecha y leve a izquierda. No se observa neumotórax. Catéter yugular izquierdo con extremo en vena cava superior. Fracturas levemente desplazadas de los arcos costales posteriores primero al tercero a izquierda. Estallido vertebral de T10. Fractura por flexocompresion de T6. Fractura proximal del cuerpo del esternón. Sonda enteral avanzada a abdomen.

Impresión:
Examen sin evidencias de lesión vascular torácica actual. Condensación y atelectasia de los lóbulos inferiores y parte de los lóbulos superiores, con signos de obstrucción bronquial posiblemente por secreciones en el lóbulo inferior derecho. Derrame pleural bilateral mayor a derecha. Ateromatosis aorto-coronaria, con placas de aspecto vulnerable en aorta descendente. Fracturas costales izquierdas, esternal y de vértebras T6 y T10.